INFORME DE TC DE TÓRAX

DESCRIPCIÓN DE HALLAZGOS:
Vía aérea principal permeable. No se observa focos de condensación. Nódulo pulmonar sólido de 5 mm en el segmento basal lateral del lóbulo inferior izquierdo (imagen 148, serie 5), que no ha variado desde 2017. Tenue vidrio esmerilado parcheado predominantemente periférico en los lóbulos inferiores, que tampoco ha variado significativamente. No se observa panal ni bronquiectasias por tracción. No se observa derrame pleural ni pericárdico. Tiroides aumentada de tamaño, con nódulos y calcificaciones bilaterales. Grandes vasos mediastínicos permeables y de calibre conservado. Placas de ateroma parcialmente calcificadas parietales aórticas. Corazón de tamaño normal, no se observa derrame pericárdico. Linfonodos mediastínicos normales. Sin lesiones óseas de carácter agresivo. Pequeñas calcificaciones mamarias bilaterales.

IMPRESIÓN DIAGNÓSTICA:
Pequeño nódulo pulmonar basal izquierdo, sin cambios. Vidrio esmerilado bibasal, inespecífico, puede corresponder a enfermedad pulmonar intersticial, también sin cambios. Bocio nodular. Ateromatosis aórtica.